Informe de TC de tórax
Descripción de hallazgos: Examen limitado por artefacto de movimiento. Árbol tráqueo-bronquial principal permeable. Grandes vasos mediastínicos de trayecto y calibre normal. Focos de relleno alveolar que compromete los segmentos basales de los lóbulos inferiores y segmento posterior del lóbulo superior derecho. Impactación mucosa de bronquios segmentarios y subsegmentarios. No se observa derrame pleural. No se observa linfonodos mediastínicos aumentados de tamaño. Corazón de tamaño normal. Vía venosa central con su extremo distal en vena cava superior. Calcificaciones parietales aorticas.
Impresión: Imágenes compatibles con neumonía multifocal. Ateromatosis calcica de aorta.